Descripción de hallazgos:
Vía aérea principal permeable. Opacidades en vidrio esmerilado periféricas de predominio en el aspecto posterior de ambas bases pulmonares, asociadas a atelectasias subsegmentarias bilaterales, que impresionan de aspecto hipoventilatorio. No se identifica imágenes de condensación ni nódulos pulmonares mayores de 5 mm. No se observa derrame pleural. Pericardio sin alteraciones. Corazón de tamaño normal. Grandes vasos mediastínicos de calibre normal. No se observan adenopatías mediastínicas. Esqueleto torácico sin evidencia de lesiones traumáticas ni infiltrativas.

Impresión:
Opacidades en vidrio esmerilado bibasales asociadas a atelectasias subsegmentarias bilaterales, de aspecto hipoventilatorio.